Informe de TC de tórax
Hallazgos: Árbol tráqueo-bronquial principal permeable. Pulmones bien insuflados, sin imágenes de condensación. Nódulo sólido de de 9mm en el segmento apicoposterior del LSI sin variaciones significativas respecto de examen previo. Nódulo de 2 mm en el lóbulo superior derecho, también sin cambios. No se observan nuevos nódulos. Superficies pleurales normales. No se observa derrame pleural. Grandes vasos mediastínicos de trayecto y calibre conservados. Placas calcificadas en aorta y coronarias. Corazón de tamaño normal. Pericardio sin alteraciones evidentes. Se observan linfonodos mediastínicos aumentados de tamaño en la región aortopulmonar de 13 mm y supraclavicular izquierdo de 10 mm; no evidentes en estudio previo.
Impresión: Nódulos pulmonares sin variaciones significativas respecto de examen previo. Adenopatías mediastínicas de reciente aparición.